Descripción de hallazgos: Aorta torácica de calibre conservado, sin dilataciones aneurismáticas. Ateroma leve caracterizado por placas parcialmente calcificadas en el arco y segmento descendente. Válvula aórtica de morfología tricúspide, de velos finos no calcificados. Troncos supraaórticos con secuencia de origen convencional, permeables en segmentos visibles, arterias subclavias permeables. Arteria pulmonar de calibre normal, no opacificada en este estudio. No se demostró adenopatías hiliares, ni mediastínicas. Arterias coronarias de origen convencional, con placas de ateroma de predominio calcificadas. No se demostró derrame pleural, ni pericárdico. Tráquea y grandes bronquios permeables, de calibre normal. Pulmones insuflados, con enfisema leve de predominio en lóbulos superiores.
Impresión diagnóstica: Ateroma aórtico y coronario. Leve enfisema pulmonar.